TOMOGRAFÍA COMPUTADA DE TÓRAX

HALLAZGOS:
Árbol traqueo-bronquial principal permeable. No se observan focos de condensación ni nódulos sospechosos. Superficies pleurales y pericardio sin alteraciones. Corazón de tamaño normal. El tronco de la arteria pulmonar mide 25 mm. Grandes vasos mediastínicos de trayecto y calibre habitual. No se observan linfonodos mayores de 10 mm. Algunos linfonodos periaórticos y retrocrurales de hasta 5 mm, sin cambios. No se observan identifican óseas traumáticas ni destructivas evidentes en esqueleto torácico

IMPRESIÓN:
Examen sin hallazgos de diseminación torácica.